Tomografía computada de tórax
Hallazgos: Árbol tráqueo-bronquial principal permeable. Bronquiectasias en segmentos basales de los lóbulos inferiores, mayor a derecha, asociadas a bandas atelectásicas. Pulmones sin imágenes de condensación. Nódulo calcificado de 7 mm en segmento basal posterior izquierdo (219), benigno. Superficies pleurales y pericardio sin alteraciones. Corazón aumentado de tamaño por dilatación de la aurícula izquierda. Grandes vasos mediastínicos de trayecto y calibre normal . Aorta con placas de ateroma parietales calcificadas y no calcificadas, algunas ulceradas en el arco distal y aorta descendente. También hay placas en el origen de los troncos supraaórticos, que se encuentran elongados. Linfonodo paratraqueal inferior derecho de 11 mm. Linfonodo subaórtico calcificado. Espondilosis dorsal. Esqueleto torácico sin lesiones infiltrativas evidentes. Leve aumento de tamaño de la glándula tiroides, con pequeños nódulos hipodensos. Hernia hiatal por deslizamiento. Pequeños nódulos hipodensos en el riñón izquierdo de aspecto quístico. Acentuada dilatación de las estructuras venosas del hilio esplénico.
Impresión diagnóstica: Bronquiectasias bibasales. Ateromatosis aórtica. Pequeña adenopatía paratraqueal inferior derecha, inespecífica. Bocio leve. Hernia hiatal. Varices del hilio esplénico.